TC de tórax
Hallazgos: Aorta torácica de calibre normal, con abundante calcificación del arco y segmento descendente. Severa calcificación de las arterias coronarias. Corazón de tamaño conservado. No observo derrame pericárdico significativo. En el mediastino hay numerosos linfonodos paratraqueales, en los hilios pulmonares y región subcarinal pero que no superan los 10 mm. La arteria pulmonar se encuentra permeable y de calibre normal en los segmentos proximales. Pulmones adecuadamente insuflados, abundante opacidades centro-lobulillares ramificadas en el segmento posterior del lóbulo superior derecho y basales de lóbulo inferior derecho, asociado a engrosamiento de las paredes bronquiales. Atelectasia pasiva en segmentos basales posteriores de ambos lóbulos inferiores. Derrame pleural bilateral de leve cuantía. Aumento difuso de la densidad del tejido adiposo mediastínico y celular subcutáneo compatible con edema. En ventana ósea se advierte alteración difusa caracterizada por aumento de la densidad radiológica del esqueleto, posiblemente en el contexto de su enfermedad de base.
Impresión: Leve derrame pleural bilateral. Extensa ateromatosis aórtica y de arterias coronarias. Edema generalizado. No se demostró colecciones intratorácicas.